HALLAZGOS: Árbol tráqueo bronquial principal permeable. Nódulo de segmento apical de lóbulo superior derecho mide 2,59 cm, de segmento anterior de este mismo lóbulo 2,31 cm, segmento anterior del lóbulo superior izquierdo 1,84 cm, segmento basal lateral del lóbulo inferior izquierdo 2,36 y segmento lingular inferior 1,8 cm. Ambos campos pulmonares persisten los múltiples nódulos evidenciados en examen previo, que en su gran mayoría han aumentado de tamaño. No hay derrame pleural. No observo adenopatías mediastínicas. Aorta y arteria pulmonar de calibre normal. Corazón de tamaño normal. No hay derrame pericardico. Un área tenuemente esclerótica del esternón en tercio superior, que no se puede descartar que corresponda a compromiso óseo secundario.
IMPRESIÓN DIAGNÓSTICA: Control de enfermedad neoplásica diseminada y múltiples lesiones secundarias pulmonares, que han aumentado de tamaño al comparar con estudio previo. Posible implante óseo esternal.